TC de tórax

Hallazgos:
Árbol traqueo-bronquial principal permeable. No se observan imágenes de condensación. Nodulo de 3 mm. de diametro paracisural derecho, inespecifico. Superficies pleurales y pericardio sin alteraciones. Corazón de tamaño normal. Calcificaciones parietales arterias coronarias y aorta. Grandes vasos mediastínicos de trayecto y calibre normales. No se observan linfonodos mediastínicos aumentados de tamaño. Esqueleto torácico con cambios degenerativos en los cuerpos vertebrales. No se observan lesiones traumáticas ni infiltrativas evidentes.

Impresión:
Ateromatosis aorto coronaria